HALLAZGOS:
Vía aérea central permeable. Engrosamiento de paredes bronquiales. Nódulos centro lobulillares en vidrio esmerilado en forma difusa, de leve predominio apical. Los numerosos focos sugerentes de bronquiolitis infecciosa no presenan variaciones significativas, salvo los del lóbulo inferior izquierdo que han remitido parcialmente. Enfisema paraseptal bilateral, sin cambios. Algunas bandas atelectásicas basales derechas, sin cambios. No se observa derrame pleural. Grandes vasos mediastínicos de trayecto y calibre normales. Ateromatosis aórtica y de arterias coronarias. Corazón de tamaño normal. No se observa derrame pericárdico. Linfonodos mediastinicos sin cambios.

IMPRESIÓN:
Enfermedad de la vía aérea y signos de bronquiolitis infecciosa. Enfisema pulmonar. Ateromatosis aorto coronaria.